HALLAZGOS: Árbol traqueo-bronquial principal permeable. Nódulos pulmonares sólidos de 5 y 4 mm los lóbulos superiores (imagen 31 y 20 respectivamente). Opacidades en vidrio esmerilado en la región declive de ambos pulmones, de aspecto hipoventilatorio. Atelectasias subsegmentarias bibasales. No se aprecia imágenes de condensación Superficies pleurales y pericardio sin alteraciones. Corazón de tamaño normal. Ateromatosis cálcica aórtica y en el origen de la subclavia izquierda. La aorta presenta placas calcificadas en la raíz, en la aorta ascendente distal, en el arco y en la aorta descendente, pero la aorta ascendente tubular no presenta calcificaciones. No se observa linfonodos mediastínicos aumentados de tamaño. Esqueleto torácico sin lesiones traumáticas ni infiltrativas evidentes.
IMPRESIÓN: Nódulos pulmonares bilaterales, inespecíficos. Ateromatosis cálcica aórtica.